TC de tórax

Hallazgos:
Árbol traqueo-bronquial principal permeable. Sonda enteral con extremo distal en estómago. Condensación y disminución de volumen de ambos lóbulos inferiores. Leve derrame pleural bilateral, mayor hacia derecha. No se observan nódulos sospechosos. Pericardio sin alteraciones. Corazón de tamaño normal. Grandes vasos mediastínicos de trayecto y calibre normales. Vías venosas yugulares derecha e izquierda con extremo distal en vena cava superior. No se observan linfonodos mediastínicos aumentados de tamaño. Esqueleto torácico sin lesiones traumáticas ni infiltrativas evidentes. Cambios degenerativos de la columna dorsal.

Impresión:
Condensación de ambos lóbulos inferiores. Leve derrame pleural bilateral.